TC de tórax
Hallazgos: Árbol tráqueo-bronquial principal permeable. Grandes vasos mediastínicos de trayecto y calibre normal. Escasas placas calcificadas en aorta ascendente, arco aortico y aorta descendente. Pulmones bien insuflados, sin sombras de condensación. Pequeño nódulo de 4 mm en el lobulo superior izquierdo de aspecto inespecifico. Pequeños nódulos calcificados de 2-3 mm de diámetro en el vértice del lobulo superior izquierdo y segmento superior del lobulo inferior izquierdo. No se observa derrame pleural. No se observa linfonodos mediastínicos aumentados de tamaño. Corazón de tamaño normal. Extensas calcificaciones en el territorio coronario.
Impresión diagnóstica: Ateromatosis calcica aortica y coronaria. Pequeño nódulo de naturaleza indeterminada en el lobulo superior izquierdo. Pequeños nódulos pulmonares calcificados de aspecto benigno.